TOMOGRAFÍA COMPUTADA DE TÓRAX

ANTECEDENTES CLÍNICOS:
Fibrosis pulmonar.

HALLAZGOS:
Tráquea y bronquios permeables, de calibre conservado. Enfermedad pulmonar intersticial caracterizado por retículo periférico con bronquiectasias por tracción y panalización de predominio basal característico de UIP. No se observan focos de condensación, nódulos ni signos de atrapamiento aéreo. Aorta torácica de trayecto y calibre conservado. Placas de ateroma en la pared aórtica y arterias coronarias. Aumento de calibre del tronco de la arteria pulmonar, mide 34 mm. Corazón de tamaño normal. Hipertrofia lipomatosa del septum interauricular. No se observan adenopatías hiliares o mediastínicas. Linfonodos cervicales inferiores y axilares normales. Estructura ósea sin lesiones destructivas o infiltrativas.

IMPRESIÓN DIAGNÓSTICA:
Enfermedad pulmonar intersticial compatible con neumonía intersticial usual. Aterosclerosis aórtica y coronaria. Aumento de calibre de la arteria pulmonar.